Informe de TC de tórax

Antecedentes clínicos:
Recambio valvular aórtico del 4 de febrero. Dehiscencia. Prótesis valvular.

Hallazgos:
La prótesis aórtica mecánica se observa bien situada y con adecuada movilidad. Adyacente a la región superior de la válvula y en relación al seno no coronariano se observa prominencia del contorno aórtico que se prolonga hacia inferior adyacente al anillo de la prótesis, de aspecto sacular, con un contorno inferior parcialmente definido y que mide 10 x 7 mm de diámetro. Este seno de valsalva también era prominente y de morfología similar en el estudio preoperatorio. En el resto del anillo se observa pequeño repliegue normal. No hay evidencia de comunicación de la cavidad ventricular con la raíz aórtica. No se observan colecciones líquidas, hemáticas perivalvulares o signos inflamatorios. Cámaras cardíacas de morfología y tamaño normal. Moderado derrame pericárdico con leve captación del pericardio en fase venosa. Líquido retroesternal postquirúrgico de aspecto hemático y escasas burbujas aéreas a este nivel. Derrame pleural bilateral leve, mayor derecha sin evidencias de tabicación. Atelectasia en el lóbulo inferior izquierdo. Suturas metálicas esternales sin signos de dehiscencia.

Impresión:
Prótesis valvular aórtica. Prominencia del seno no coronariano que se proyecta adyacente al anillo de la prótesis valvular y impresiona corresponder a cambios postquirúrgicos. Un pseudoaneurisma parece menos probable. Se sugiere controlar. No se observan comunicaciones anormales entre la cavidad ventricular y la aorta. Moderado derrame pericárdico. Derrame pleural bilateral leve mayor derecha y atelectasia pasiva del lóbulo inferior izquierdo.